Informe de TC de tórax

Descripción de hallazgos:
Árbol traqueo-bronquial principal permeable. No se identifican imágenes de condensación. Atelectasia subsegmentaria basal derecha. Imagen quística aislada de 6 mm en el segmento posterior de LSD. Superficies pleurales y pericardio sin alteraciones. Corazón de tamaño normal. Grandes vasos mediastínicos de trayecto y calibre normales. Calcificaciones parietales aórticas. No se observan linfonodos mediastínicos aumentados de tamaño. No se identifican lesiones óseas de aspecto agresivo. Higado de forma y tamaño conservado, con disminución difusa de su densidad. Imagen hipodensa de aspecto quistico en segmento IV, de 34 mm de diametro mayor.

Impresión:
Ateromatosis aortica. Esteatosis hepática. Imagen focal hepática de aspecto quístico.